Tomografía computada de tórax
Hallazgos: Árbol tráqueo-bronquial principal de calibre normal y permeable. Pulmones bien insuflados, sin condensación ni nódulos. No hay derrame pleural ni neumotórax. Aorta torácica, troncos arteriales supra aórticos y arteria pulmonar de calibre normal y permeables. Corazón de tamaño normal, sin derrame pericardico. No se observa linfonodos mediastínicos mayores a 10 mm. En estudio con ventana ósea se observa fractura de las apófisis transversas izquierdas de L2 y L3, sin desplzamiento significativo.
Impresión diagnóstica: Fractura de apófisis transversas izquierdas L2 y L3.